Tomografía computada de tórax

Hallazgos:
Árbol traqueo-bronquial principal permeable. No se observa focos de condensación. Los nódulos sólidos en el lóbulo medio de hasta 7 mm (imágenes 149 y 153) no han presentado variaciones desde 2014. Otros nodulillos menores de 5 mm también sin cambios. No han aparecido nuevos nódulos. Enfisema centrolobulillar bilateral leve a moderado. No se identifica derrame pleural ni neumotórax. Superficie pericárdica sin alteraciones. Corazón de tamaño normal. Grandes vasos mediastínicos de calibre y trayecto normales. Placas de ateromas calcificadas en el arco aórtico y en arteria coronaria izquierda. No se observa linfonodos mediastínicos aumentados de tamaño. Esqueleto torácico sin lesiones traumáticas ni infiltrativas evidentes.

Impresión diagnóstica:
Nódulos pulmonares, estables desde 2014. Enfisema pulmonar. Ateromatosis aorto-coronaria.